Tomografía computada de tórax
Hallazgos: Árbol traqueo-bronquial principal permeable. Impactaciones mucosas de la vía aérea distal. Cambios actínicos apicales en el pulmón derecho y en la periferia del lóbulo medio. No se observa nódulos pulmonares de carácter sospechoso. Pequeños focos de vidrio esmerilado en el segmento apicoposterior del lóbulo superior izquierdo, inespecíficos, posiblemente inflamatorios. Superficie pleural y pericardio sin alteraciones. Corazón de tamaño normal. Grandes vasos mediastínicos del trayecto calibre conservados. Cambios quirúrgicos en la mama derecha. Linfonodos axilares izquierdos calcificados, no identifico adenopatías según criterio de tamaño. No observo lesiones óseas traumáticas ni destructivas.
Impresión diagnóstica: Sin evidencias de diseminación torácica. Cambios actínicos pulmonares derechos.